HALLAZGOS: Se obtiene adecuado contraste de la arteria pulmonar y sus ramas, lA cual mide 23 mm previo a la bifurcación. No se observan defectos de llene sugerentes de trombos. Corazón levemente aumentado de tamaño en forma global. No se observan signos de derrame pericárdico. No se observa adenopatías mediastínicas. Árbol tráqueo bronquial permeable con finas calcificaciones de las paredes de sus ramas. Aorta de trayecto y calibre habitual. Moderado derrame pleural bilateral, asociado a atelectasias pasivas en sus bases. Elementos de osteosíntesis en los cuerpos vertebral dorsales bajos. Irregularidad de las plataformas vertebrales en forma multisegmentaria, compatible con su patología de base.
IMPRESIÓN DIAGNÓSTICA: Examen negativo para tromboembolismo pulmonar. Moderado derrame pleural bilateral, asociado a atelectasias pasivas bibasales.